Tomografía computada de tórax
Hallazgos: Vía aérea principal permeable. Secuelas de traqueostomía. Han aparecido focos de condensación parenquimatosa peribroncovasculares en el lóbulo medio y en el lóbulo inferior izquierdo, y opacidades en vidrio esmerilado bilaterales, de predominio en el lóbulo inferior izquierdo. Persiste sin cambios significativos las atelectasias bibasales y la atelectasia de aspecto crónico del lóbulo medio, los cambios fibrorretráctiles pulmonares en lóbulos superiores y el mínimo enfisema pulmonar centrolobulillar. No se observa derrame pleural ni pericárdico. Corazón de tamaño normal. Grandes vasos mediastínicos de calibre normal. No se identifican linfonodos mayores de 10 mm. Reservorio quimioterapia en hemitórax derecho con catéter con extremo distal en vena cava superior. El resto de examen no ofrece nuevos hallazgos de relevancia que consignar.
Impresión diagnóstica: Progresión de las opacidades parenquimatosas compatibles con focos de condensación descritas en examen previo, con mayor compromiso predominando en el lóbulo medio y lóbulo inferior izquierdo..